INFORME DE TC DE TÓRAX
DESCRIPCIÓN DE HALLAZGOS: Tráquea y bronquios principales de calibre normal, permeables. Engrosamiento bronquial. Enfisema centrolobulillar moderado de predominio en lóbulos superiores y leve paraseptal. Focos de condensación con componente atelectásico en lóbulo inferior izquierdo y otro de menor tamaño en língula. Leve derrame pleural izquierdo de aspecto loculado y con densidad líquida, localizado en cavidad pleural posterolateral. Se asocia engrosamiento pleural ipsilateral, sin identificar áreas nodulares. Atelectasias subsegmentarias en lóbulo inferior derecho. Engrosamiento intersticial en segmentos insuflados de la língula y algunas opacidades nodulares subpleurales adyacentes al derrame, con el aspecto de linfonodos, posiblemente en contexto de congestión linfática. Corazón de tamaño normal. Aumento de atenuación del tejido graso peri epicárdico izquierdo contiguo al derrame, no definiéndose colecciones. Grandes vasos mediastínicos permeables y de calibre conservado. Adenopatías en hilio pulmonar izquierdo de hasta 12 mm y periesofágicas de 9 mm. Esqueleto torácico sin lesiones agresivas evidentes.
IMPRESIÓN DIAGNÓSTICA: Derrame pleural loculado a izquierda asociado a condensación atelectásica lobar inferior izquierda y parcial de la língula. Adenopatías hiliares y mediastínicas, de aspecto reactivo. Moderado enfisema pulmonar.